INFORME DE TC DE TÓRAX

HALLAZGOS:
Árbol traqueo bronquial principal permeable. Persisten extensos focos de condensación en el lóbulo superior derecho y lóbulo inferior izquierdo, de similar magnitud. Persisten nódulos y condensaciones nodulares bilaterales, algunos parcialmente calcificados, sin cambios significativos. Múltiples quistes pulmonares de hasta 51 mm, asociado a opacidades en vidrio esmerilado, gran parte adyacentes a los focos de relleno alveolar, en contexto de patología de base conocida. Engrosamiento septal de predominio basal derecho, sin cambios. Leve derrame pleural bilateral, mayor a izquierda, sin cambios. Pericardio sin alteraciones. Corazón de tamaño aumentado a expensas de las cuatro cámaras. Dilatación del tronco de la arteria pulminar, mide 39 mm, sin cambios. Circulación colateral cervical y en la pared torácica hacia sistema ácigos, segundaria a trombosis crónica de vena yugular izquierda, sin variaciones. Restantes vasos mediastínicos de calibre y trayecto conservado. Adenopatías mediastínicas, hiliares y paratraqueales derechas, de hasta 20 mm, sin variaciones Esqueleto torácico sin lesiones traumáticas ni infiltrativas evidentes.

IMPRESIÓN DIAGNÓSTICA:
Extensas condensaciones en lóbulo superior derecho e inferior izquierdo, sin cambios significativos. Enfermedad pulmonar difusa conocida, con las características de neumonía intersticial linfoidea asociada a amiloidosis, estable. Leve derrame pleural bilateral, sin cambios. Adenopatías mediastínicas e hiliares, sin cambios. Cardiomegalia y dilatación del tronco de la arteria pulmonar, sin cambios. Trombosis crónica de vena yugular izquierda, con desarrollo de circulación colateral.